Hallazgos:
Árbol traqueo-bronquial principal permeable. No se observan focos de condensación ni nódulos de carácter sospechoso. Superficies pleurales y pericárdica sin alteraciones. Corazón de tamaño normal. Grandes vasos mediastínicos de calibre normal. Origen común del tronco braquiocefálico y de la arteria carótida común izquierda, como variante anatómica. Calcificaciones en las arterias coronarias. No se observan linfonodos mediastínicos aumentados de tamaño. Esqueleto torácico sin lesiones traumáticas ni infiltrativas evidentes Ascenso de la unión esófago-gástrica hacia la cavidad torácica, conformando una hernia hiatal de aproximadamente 34 mm de diámetro. Nódulos tiroideos hipodensos bilaterales, de hasta 9 mm en el lóbulo izquierdo.

Impresión diagnóstica:
Hernia hiatal. Ateromatosis coronaria. Nódulos tiroideos bilaterales.